Antecedentes clínicos de Ca de endometrio. Hallazgos. Tráquea y bronquios de calibre normal, permeables. No se identifican lesiones nodulares pulmonares ni áreas de condensación. No se observa derrame pleural. Corazón de tamaño normal. Calcificaciones en anillo valvular mitral. Arteria pulmonar de calibre normal. Aorta de calibre y trayecto normales. Algunas calcificación en arterias coronarias principalmente DA. No se identifica adenopatías en mediastino. No se observa lesiones óseas destructivas. Cambios degenerativos de la columna dorsal.
IMPRESIÓN: Examen sin evidencias diseminación al tórax por su enfermedad base. Ateromatosis coronaria.